Tomografía computada de tórax
Hallazgos: Tráquea y bronquios fuentes permeables. Marcado ascenso de la cúpula frénica derecha, alcanza el nivel del arco aórtico, determinando atelectasia de gran parte de los lóbulos medio e inferior derecho. No se observa focos de condensación. En el pulmón izquierdo no se observa nódulos de carácter sospechoso, sólo un pequeño nódulo calcificado, benigno y otros nódulos de 3 mm periféricos, que no han variado. No se observa derrame pleural. Grandes vasos mediastínicos de calibre normal. Corazón desplazado hacia izquierda órganos abdominales que además producen compresión de la aurícula derecha. No se observa derrame pericárdico, tampoco adenopatías. Unidad generadora en tejido adiposo subcutáneo del flanco derecho, con electrodos que ascienden por el tejido subcutáneo dorsal derecho, con extremos distales no visibles. Sin lesiones óseas de carácter agresivo. Costilla cervical bilateral, como variante anatómica, la izquierda articula con el primer arco.